TC de tórax

Hallazgos:
Cambios postquirúrgicos en mediastino, donde se ha resecado la lesión tumoral polipoidea auricular izquierda visible en estudio previo. Aumento de la densidad del tejido adiposo en mediastino anterior y moderado enfisema que se extiende hacia las partes blandas anteriores del tórax y a la región cervical baja. No se identifican colecciones propiamente tales. Contenido denso retroesternal de aspecto hemático de 20 mm de espesor, con una extensión cefalocaudal aproximada de 10 cm, que impresiona en relación al trayecto residual del tubo de drenaje subxifoideo. Corchetes quirúrgicos en mediastino. Esternotomía con adecuado afrontamiento óseo y cerclajes esternales en buena ubicación. No se definen colecciones en relación a las partes blandas extratorácicas adyacentes al sitio de esternotomía. Leve derrame pleural bilateral, con densidad líquida, sin signos de loculación. Leve cantidad de líquido pericárdico. Corazón de tamaño normal, con septo interauricular indemne. No se identifican trombos intracavitarios. Tampoco se observan trombos en arteria pulmonar y en sus ramas principales evaluables. Tráquea y bronquios principales permeables. No se observan focos de condensación ni nódulos pulmonares sospechosos. Atelectasias subsegmentarias en ambos lóbulos inferiores, língula y lóbulo medio. Aorta torácica de calibre normal en todos sus segmentos. Troncos supraaórticos de calibre normal y permeables. No se identifican adenopatías en mediastino. Esqueleto torácico sin lesiones de aspecto agresivo evidentes.

Impresión diagnóstica:
Moderado neumomediastino y cambios de aspecto inflamatorio en mediastino anterior, no identificando colecciones propias de tales. Hallazgos que si bien pueden estar en contexto postquirúrgico reciente, resulta imprescindible correlacionar con clínica para considerar un proceso infeccioso agregado. Pequeño hematoma retroesternal. Leve derrame pleural bilateral y pericárdico.